Descripción de hallazgos: Árbol traqueo-bronquial principal permeable. Múltiples micronódulos bilaterales de distribución perilinfática, de predominio basal izquierdo. Opacidad parenquimatosa retráctil en la región central del lóbulo superior derecho, asociada a bronquiectasias. Múltiples granulomas calcificados de hasta 5 mm en ambos pulmones. Algunos quistes aéreos pulmonares bilaterales. Algunos linfonodos mediastínicos con calcificación periférica. Residuos pleuroparenquimatosos biapicales. Defecto diafragmático posterior derecho con contenido adiposo. Superficies pleurales y pericardio sin alteraciones. Corazón de tamaño normal. Ateromatosis cálcica coronaria. Grandes vasos mediastínicos de trayecto y calibre normales. Ateromatosis cálcica aórtica y de vasos supraaórticos. Espondilosis dorsal. Acuñamiento anterior del séptimo y onceavo cuerpo vertebral dorsal. Fractura consolidada del aspecto posterolateral de la séptima y octava costilla izquierda. Quistes renales derechos. Colelitiasis.
Impresión diagnóstica: Alteración pulmonar difusa caracterizada por patrón micronodular de distribución perilinfática, asociado a adenopatías mediastínicas parcialmente calcificadas, como principal diagnóstico diferencial plantea silicosis. En este contexto la opacidad retráctil del lóbulo superior derecho debe corresponder un foco de fibrosis masiva progresiva, con medida de seguridad se sugiere controlar su evolución con tomografía computada. Ateromatosis aórtica y coronaria. Colelitiasis.